Informe de TC de tórax
Descripción de hallazgos: Árbol traqueo-bronquial principal permeable. Leve neumotórax derecho. Atelectasia del lóbulo medio e inferior derecho y atelectasia segmentaria del lóbulo inferior izquierdo. No se observa nódulos sospechosos. Leve derrame pleural derecho. Pericardio sin alteraciones. Corazón de tamaño normal. Grandes vasos mediastínicos de trayecto y calibre normales. No se observan linfonodos mediastínicos aumentados de tamaño. Esqueleto torácico sin lesiones traumáticas ni infiltrativas evidentes. Espondilosis dorsal.
Impresión diagnóstica: Leve neumotórax derecho. Atelectasia del lóbulo medio e inferior derecho y atelectasia segmentaria del lóbulo inferior izquierdo. Leve derrame pleural derecho.